INFORME DE TC DE TÓRAX

DESCRIPCIÓN DE HALLAZGOS:
Pulmones hipoinsuflados. Nódulo subpleural de 8 mm de diámetro en el lóbulo medio, sin variaciones. Ha aparecido un nódulo de 3 mm en el lóbulo medio, cercano al nódulo antes mencionado. Nódulo de 7 mm en el segmento basal anteromedial del lobulo inferior izquierdo (yuxtadiafragmatico). En análisis retrospectivo ya estaba presente en TAC previo, y no presenta variaciones. El árbol traqueo bronquial principal se observa permeable. Las estructuras vasculares mediastínicas no presentan alteraciones. No observo linfonodos mediastínicos aumentados de tamaño. Cámaras cardíacas de tamaño normal. En ambas bases pulmonares se observa áreas de atenuación en vidrio esmerilado, posiblemente por hipoventilación. Fina banda atelectásica o cicatricial en el segmento lingular inferior.